Tomografía computada de tórax

Descripción de hallazgos:
Árbol traqueo-bronquial principal permeable. Pequeño traqueocele posterolateral superior derecho. Nódulos pulmonares sólidos bilaterales, algunos de centro hipodenso, de diferentes tamaños, el mayor subpleural en el segmento basal anteromedial del lóbulo inferior izquierdo de 16 mm. Enfisema paraseptal y centrolobulillar bilateral, de predominio en lóbulos superiores. Leve derrame pleural bilateral asociado a atelectasias parcial de los lóbulos inferiores. Tronco de la arteria pulmonar de calibre normal. Aorta elongada, con placas ateromatosas parietales y en troncos supraaórticos, algunas calcificadas y otras hipodensas de superficie irregular, especialmente en aorta descendente. Pequeña dilatación sacular de la pared lateral del istmo aórtico de 10 mm. Adelgazamiento parietal y dilatación de la región apical del ventrículo izquierdo, con hipodensidad del miocardio, sugerente de secuela isquémica. Extensas placas ateromatosas calcificadas en arterias coronarias. No se observan linfonodos mediastínicos aumentados de tamaño. Esqueleto torácico sin lesiones.

Impresión diagnóstica:
Nódulos pulmonares bilaterales compatibles con implantes secundarios. Leve derrame pleural bilateral asociado a atelectasias parcial de los lóbulos inferiores. Enfisema pulmonar. Aneurisma apical del ventrículo izquierdo. Ateromatosis aórtica, de troncos supraaórticos y arterias coronarias, con placas de aspecto vulnerable aórticas. Pequeña dilatación sacular del istmo aórtico.